Antecedentes clínicos: Shock séptico foco abdominal, isquemia mesentérica, se compara con Angiotc del 9 de abril de 2019.
Descripción de hallazgos: Artefacto por movimiento respiratorio, que disminuye la calidad de imagen. Vía aérea principal permeable, con algunas secreciones. Tubo traqueal con extremo distal a 41 mm de la carina. Atelectasia de gran parte de los lóbulos inferiores. Han aparecido opacidades en vidrio esmerilado en los segmentos posteriores de los lóbulos superiores, inespecíficas. Enfisema centrolobulillar confluente bilateral y paraseptal leve. Derrame pleural bilateral leve a moderado, sin signos de loculación y con densidad de agua. Grandes vasos mediastínicos permeables y de calibre conservado. Placas de ateroma parcialmente calcificadas parietales aórticas. Imagen hipodensa compatible con trombo en la vena yugular interna derecha adosada a catéter, cuyo extremo distal se ubica en la vena braquiocefálica derecha. Corazón de tamaño conservado. Calcificaciones en los planos valvulares aórtico y mitral y en arterias coronarias. No se observa derrame pericárdico. Pequeños nódulos hipodensos tiroideos bilaterales. Linfonodos paratraqueales inferiores izquierdos de hasta 10 mm. Sonda enteral avanzada abdomen. Acuñamientos vertebrales dorsales y lumbares múltiples. Secuela de fractura del cuerpo del esternón. Fracturas con signos de consolidación en evolución del quinto y séptimo arco costales anteriores izquierdos. Catéter yugular izquierdo con extremo distal en vena braquiocefálica izquierda. Catéter epicutáneo derecho con extremo distal en vena cava superior.
Impresión diagnóstica: Atelectasia de los lóbulos inferiores. Leve a moderado derrame pleural bilateral. Trombo adosado catéter en vena yugular interna derecha. Enfisema pulmonar. Nódulos tiroideos. Ateromatosis aortocoronaria. Acuñamientos vertebrales y fracturas costales izquierdas.